DESCRIPCIÓN DE HALLAZGOS: Absceso pulmonar, se compara con examen de 24 septiembre de 2019. Hallazgos. Tráquea permeable. No hay cambios significativos en las condensaciones bilaterales, persistiendo las cavitaciones de la gran condensación del lóbulo superior derecho, sólo discreta disminución de algunos nódulos centrolobulillares de lóbulo superior izquierdo. Derrame pleural bilateral moderado, con densidad de agua, mayor que en estudio previo. Corazón y grandes vasos sin cambios. Leve derrame pericárdico. Tampoco hay variaciones significativas en las adenopatías mediastínicas. Catéteres centrales izquierdos con extremos en vena cava superior. Leve ascitis. El resto del estudio no presenta cambios significativos.